Tomografía computada de tórax
Hallazgos: Árbol tráqueo-bronquial principal permeable. Grandes vasos mediastínicos de trayecto y calibre normal. Pulmones bien insuflados, sin imágenes de condensación. Nódulo pulmonar ubicado en segmento lateral del lóbulo medio, sin cambios con respecto a examen previo. Se han agregado opacidades en vidrio esmerilado bilateral de distribución parcheada asociado a un leve reticulado periférico. No se observa derrame pleural. No se observa linfonodos mediastínicos aumentados de tamaño. Corazón de tamaño normal.
Impresión: Nódulo pulmonar derecho de naturaleza indeterminada, sin cambios significativos con respecto a estudio previo. El patrón de vidrio esmerilado visible puede estar en el contexto de focos inflamatorios-infecciosos o toxicidad pulmonar a quimioterapia.